TC de tórax
Hallazgos: Se logra adecuado contraste a nivel de arteria pulmonar y ramas segmentarias. No se observan defectos de llene sugerentes de trombos. Arteria pulmonar a nivel de la bifurcación de calibre normal. Cámaras cardiacas de tamaño normal, sin desviación de septo y con relación VD/VI menor a 1. Árbol tráqueo-bronquial principal permeable. Grandes vasos mediastínicos de trayecto y calibre normal. Como variante anatómica se observa cisura accesoria inferior bilateral. Pulmones bien insuflados, sin imágenes de condensación. Presenta enfisema centrolobulillar. Se observan algunas opacidades pulmonares basales inferiores de aspecto reticular, mayor a derecha asociadas a bronquiolectasias y engrosamiento septal, hallazgos de características inespecíficas. Nodulo de 4.5 mm en LII (segmento basal posterior) de aspecto indeterminado. No se observa derrame pleural. No se observa linfonodos mediastínicos aumentados de tamaño. Aorta con calcificaciones parietales.
Impresión: Examen negativo para tromboembolismo pulmonar. Nódulo pulmonar indeterminado en LII. Enfisema centrolobulillar. Ateromatosis aórtica.